HALLAZGOS: Árbol tráqueo-bronquial principal permeable, con tubo endotraqueal a 1,7 cm de la carina. Ocupación del lumen del bronquio intermedio y bronquio lobar inferior izquierdo por secreciones.. Pulmones hipoinsuflados, con condensación y atelectasia de ambos lóbulos inferiores. Nódulos de 3mm en segmento anterior de LSD y de 2mm en lóbulo medio. No se observa derrame pleural. No se observa linfonodos mediastínicos aumentados de tamaño. Grandes vasos mediastínicos de trayecto y calibre normal. Calcificaciones parietales en aorta toráxica y arteria subclavia izquierda. Corazón aumentado de tamaño. Derrame pericardico laminar Sonda enteral con su extremo distal en estomago. Cateter de derivacion ventrículo peritoneal en pared toráxica derecha. La opacidad visible en la radiografía de torax es generada por una deformidad de la parrilla costal derecha por fracturas costales antiguas.
IMPRESIÓN DIAGNÓSTICA: Condensación y atelectasia de ambos lóbulos inferiores. Derrame pericardico. Pequeños nódulos pulmonares de naturaleza indeterminada.